TC de tórax

Hallazgos:
Árbol tráqueo-bronquial principal permeable. Grandes vasos mediastínicos de trayecto y calibre normal. Calcificaciones parietales del arco aortico y de aorta torácica. Pulmones bien insuflados, sin imágenes de condensación. 2 nódulos calcificados en el segmento apical del lóbulo superior derecho, de 3mm. Algunas imágenes de nódulos centrolobulillares, con configuración en árbol en brote en el segmento lingular, que puede corresponder a un proceso infeccioso de la vía aérea. No se observa derrame pleural. No se observa linfonodos mediastínicos aumentados de tamaño. Corazón de tamaño normal. Derrame pericardico laminar.

Impresión:
La configuración de los nódulos centrolobulillares en árbol en brote descritos en el segmento lingular, pueden corresponder a un proceso de origen infeccioso de la vía aérea. Nódulos calcificados apicales derechos, benignos. Derrame pericardico laminar. Ateromatosis aortica.